Tomografía computada de tórax

Hallazgos:
Examen técnicamente adecuado, con buena opacificación de la arteria pulmonar y sus ramas. No se observan defectos de llene en el árbol arterial pulmonar compatibles con trombos. Tronco de la arteria pulmonar de 30 mm de diámetro. Cámaras cardiacas de tamaño conservado, con relación VD/VI < 1. Arco aórtico, aorta descendente y vasos supraaórticos con placas ateromatosas parcialmente calcificadas. No se observan áreas de disección. Resto de los grandes vasos mediastínicos sin alteraciones. Linfonodos calcificados mediastínicos e hiliares derechos. Superficies pleurales y pericardio sin alteraciones. Árbol traqueo-bronquial principal permeable. Pulmones sin imágenes de condensación ni nódulos mayores de 4 mm. Atelectasias subsegmentarias bibasales y de língula. Esqueleto torácico sin lesiones traumáticas ni infiltrativas evidentes. Parénquima tiroideo de aspecto heterogéneo. Incidentalmente se observan aerobilia y un divertículo duodenal de similares características que en estudio previo. Divertículos de colon transverso y descendente sin signos de complicación.

Impresión diagnóstica:
Examen sin evidencias de tromboembolismo pulmonar. Leve dilatación del tronco de la arteria pulmonar, sin cambios. Ateromatosis aórtica y de vasos supraaórticos Atelectasias subsegmentarias bibasales y de língula Aerobilia sin cambios. Divertículos de colon sin signos de complicación.